TC de tórax
Hallazgos: Tráquea y bronquios principales permeables. Pulmones poco insuflados, atelectasias lineales de predominio basal bilateral. No observo nódulos o masas pulmonares sospechosos. La raíz aórtica tricúspide, con leve engrosamiento calcificación de los velos. Los diámetros de la raíz aórtica son: Anillo 29 x 22 mm. Senos 42 mm. Unión seno tubular 31 mm. La aorta ascendente tubular alcanza diámetro de 40 mm a 4 cm del plano valvular. El arco aórtico de calibre normal (33 mm) Aorta descendente torácica distal presenta leve dilatación fusiforme, con diámetro de hasta 35 mm. Placas de ateroma de predominio no calcificadas en el arco, y en segmento descendente de la aorta , donde presentan superficie irregular. Ateromatosis coronaria con enfermedad difusa severa de los tres vasos nativos, puentes permeables para la CD, circunfleja y mamario interno izquierdo.
Impresión diagnóstica: Dilatación leve de la aorta ascendente y el segmento distal de aorta descendente torácica. Ateromatosis aórtica y coronaria, placas de superficie regular de la aorta descendente.